Tomografía computada de tórax
Descripción de hallazgos: Árbol traqueo bronquial principal permeable. En el parénquima pulmonar persiste un compromiso difuso, caracterizado por micro nódulos de distribución peri linfáticas presentes en ambos lóbulos superiores y opacidades reticulares de distribución periférica. Se ha mantenido el tamaño del linfonodo descrito en el hilio pulmonar izquierdo en examen anterior. Persiste una dilatación leve de la aorta ascendente, que alcanza 4.3 cm, sin variación. Corazón de tamaño normal. Algunas calcificaiones parietales aórticas. No se observa derrame pleural. Linfonodo celiaco calcificado. Dilatación pielocaliciaria derecha. Signos de enfermedad degenerativa de la columna vertebral dorsal.
Impresión: Enfermedad pulmonar intersticial que no presenta cambios evolutivos respecto a examen anterior. Dilatación de la aorta ascendente sin cambio respecto a examen previo.